Antecedentes: Obs TEP versus síndrome del pulmón encogido.
Hallazgos: En el territorio vascular pulmonar no se observan defectos de llene que sugieran trombos. El tronco de la arteria pulmonar aumentada de calibre, mide 32 mm. Corazón de tamaño normal. La relación VD - VI es menor de 1. Aorta torácica de trayecto y calibre conservado. La relación arteria pulmonar / aorta es mayor de 1. No se observan adenopatías hiliares o mediastínicas. Tráquea y bronquios permeables. No se observan focos de condensación, atelectasias o nódulos. Superficies pleurales sin engrosamientos o derrame. Ruptura ósea sin lesiones destructivas o infiltrativas.
Impresión diagnóstica: Examen sin hallazgos sugerentes de tromboembolismo pulmonar. Signos de hipertensión pulmonar.